TOMOGRAFÍA COMPUTADA DE TÓRAX

HALLAZGOS:
Vía aérea principal permeable, con algunas secreciones en el lumen de la tráquea. Tubo traqueal con extremo distal a 29 mm de la carina. Engrosamiento bilateral de las paredes bronquiales, con escasos fenómenos de impactación mucosa en la vía aérea distal. No se observa focos de condensación ni nódulos pulmonares sospechosos. Algunos pequeños nódulos pulmonares bilaterales menores de 4 mm de predominio periférico en lóbulos superiores. No se observa derrame pleural. Grandes vasos mediastínicos de calibre conservado. Calcificaciones parietales aórticas y en troncos supraaórticos. Corazón de tamaño normal. Calcificaciones en arterias coronarias. No se observa derrame pericárdico. Linfonodos mediastínicos de tamaño normal. Tiroides heterogénea. Algunas burbuja de gas en estructuras venosas del mediastino, posiblemente post punción. Aumento de volumen y calcificaciones de partes blandas perihumerales derechas. Signos de daño hepático crónico y severa ascitis en los cortes visibles del abdomen. Aumento de densidad del tejido adiposo subcutáneo de la pared toracoabdominal sugerente de edema. Secuelas de fracturas de los arcos costales izquierdos 4º a 8º, con signos de no unión.

IMPRESIÓN DIAGNÓSTICA:
Pequeños nódulos pulmonares bilaterales, inespecíficos. Ateromatosis aortocoronaria y de troncos supraaórticos. Signos de daño hepático crónico asociado a ascitis severa.